Tomografía computada de tórax
Descripción de hallazgos: La aorta torácica presenta ateromatosis difusa con calcificaciones parietales que en relación al segmento distal de la aorta ascendente presenta irregularidades parietales con adelgazamiento de la placa ateromatosa y saliente de perfil de aspecto sacular 13 x 7 mm, sin hematoma intramural asociado. Ateromatosis de los vasos supraaórticos con disminución de calibre en el origen del tronco braquiocefálico en aproximadamente 50%, por placa hipodensa no calcificada, además con disminución de calibre en 50% de la arteria subclavia derecha en su tercio medio, por placa no calcificada. El resto de los vasos mediastínicos no presentan alteraciones significativas. Ateromatosis de las arterias coronarias. Medidas de la aorta: Tronco de la arteria pulmonar de 24 mm de diámetro. Corazón de tamaño normal. Linfonodos mediastínicos de tamaño normal. Superficies pleurales y pericardio sin alteraciones. Árbol traqueo-bronquial principal permeable. Escaso contenido mucoso de la tráquea. Pulmones adecuadamente insuflados, sin imágenes de condensación ni nódulos. Enfisema pulmonar centroacinar difuso con mayor compromiso de los segmentos apicales bilaterales. Pequeño nódulo tiroideo del lóbulo izquierdo de 6 mm hipodenso. Esqueleto torácico sin lesiones.
Impresión: Ateromatosis aórtica torácica difusa con placa ulcerada a nivel de la aorta ascendente. Ateromatosis coronaria y de vasos supraaórticos. Estenosis del 50% en el origen del tronco braquiocefálico y estenosis de un 50% en el tercio medio de la arteria subclavia derecha, ambas por placas no calcificadas. Enfisema pulmonar. Nódulo del nódulo tiroideo izquierdo.